Tomografía computada de tórax
Hallazgos: Vía aérea principal permeable. Enfermedad pulmonar intersticial difusa, caracterizada por retículo intra e inter lobulillar, con un gradiente ápico basal y algunas zonas de compromiso peribroncovascular, asociado a bronquiectasias y bronquiolectasias por tracción y leve vidrio esmerilado. No se observa áreas de panalización. Pequeños nódulos calcificados menores a 3 mm bilaterales. No se observan nódulos pulmonares sospechosos. No se observan imágenes de condensación, derrame pleural ni neumotórax. Superficies pleurales lisas. Corazón de tamaño normal. Ateromatosis coronaria, con signos de signos de revascularización miocárdica. Ateromatosis del arco aórtico, aorta descendente y el origen de los troncos supraaórticos. Como variante anatómica se observa las carótidas comunes en relación al espacio prevertebral. La aorta ascendente mide 34 mm y el tronco de la arteria pulmonar 29 mm. No se observa linfonodos mediastínicos aumentados de tamaño. Pequeña hernia hiatal por deslizamiento. No se observan lesiones destructivas en el esqueleto torácico. Alambre de esternotomía continuos. Cálculo calcificado en vesícula biliar. Pequeñas calcificaciones en la cola pancreática.
Impresión diagnóstica: Enfermedad pulmonar intersticial difusa con fibrosis, con un patrón de posible UIP. Hernia hiatal. Ateromatosis cálcica aórtica, de troncos supraaórticos y coronaria. Colelitiasis.